Informe de TC de tórax
Hallazgos: Aorta de trayecto y calibre conservado. Presenta algunas placas de ateroma a nivel del cayado y su porción infrarrenal. No se observan hematomas intramurales, signos sugerentes de disección aórtica ni ulcera perforante. Sus ramas principales, tronco celiaco, arteria mesentérica superior y arterias renales de trayecto y calibre conservado, sin áreas de estenosis. Corazón de tamaño conservado, presenta aumento del grosor de la pared del ventrículo izquierdo. Moderada cantidad de derrame pericárdico. No se observan linfonodos mediastínicos. Moderado a severo derrame pleural bilateral.
Impresión: Derrame pericárdico. Derrame pleural bilateral. Signos de hipertrofia del ventrículo izquierdo.